Descripción de hallazgos: Árbol traqueo-bronquial principal permeable. Nódulos pulmonares bilaterales de distribución al azar, sin cambios significativos con respecto a estudio previo. El mayor se ubica en el segmento apicoposterior del lóbulo superior izquierdo, mide 10 mm (imagen 128). No han aparecido nuevos nódulos. No se observa focos de condensación. Superficies pleurales y pericardio sin alteraciones. Grandes vasos mediastínicos de trayecto y calibre normales. No se observa linfonodos mediastínicos aumentados de tamaño. Esqueleto torácico sin lesiones traumáticas ni infiltrativas evidentes. Reservorio subcutáneo pectoral derecho con catéter con extremo distal insinuado en aurícula derecha.
Impresión: Nódulos pulmonares bilaterales estables.